Informe de TC de tórax
Hallazgos: Árbol traqueo-bronquial principal permeable. Grandes vasos mediastínicos de trayecto y calibre normal. Consolidación de ambos lóbulos inferiores mayor a izquierda y de parte de la língula, asociada a derrame pleural bilateral. En fase contrastada, existe una imagen laminar hiperdensa en el espesor del derrame basal izquierdo, que puede corresponder a foco de sangrad No se observa linfonodos mediastínicos aumentados de tamaño ni neumomediastino. Corazón de tamaño normal. Fracturas no desplazadas del aspecto anterior de los arcos costales 3ro al 6to izquierdos.
Impresión: Consolidación de lóbulos inferiores y língula. No es posible descartar que correspondan a focos de contusión pulmonar. Derrame pleural bilateral. Probable foco de sangrado activo basal izquierdo. Fracturas costales izquierdas.